TC de tórax

Hallazgos:
Arteria pulmonar y sus ramas lobares y segmentarias permeables, de calibre y trayecto conservados, sin imágenes intraluminales sugerentes de trombos. Tronco de la arteria pulmonar de 2,8cm de diametro. La relacion ventriculo derecho/ ventriculo izquierdo es menor a 1. Aorta de trayecto y calibre normales con ateromatosis calcica parietal. No observo linfonodos mediastinicos aumentados de tamaño. Tráquea y bronquios principales permeables. Hernia de Bochdalek bilaterales mayor a izquierda. Algunas opacidades parenquimatosas bibasales que pudieran corresponder a fenómenos de Hipoventilación. Quiste de 2cm en el segmento anterior del lóbulo superior izquierdo.

Impresión diagnóstica:
Exámen sin evidencia de tromboembolismo pulmonar. Ateromatosis calcica de aorta torácica. Hernias de Bochdalek bilaterales.